Informe de TC de tórax
Descripción de hallazgos: Árbol tráqueo-bronquial principal permeable, con nódulos traqueales, los cuales no han variado respecto a estudio previo. Engrosamiento difuso de las paredes bronquiales hacia los lóbulos inferiores. Han aparecido extensos focos de condensación en ambos lóbulos superiores, língula y lóbulos inferiores, con imágenes en vidrio esmerilado periféricas adyacentes a éstos. Los múltiples nódulos pulmonares de distribución al azar, impresionan sin cambios significativos en su tamaño. Tubo de drenaje pleural con extremo distal en el tercio superior de la cavidad pleural. Ha disminuido el derrame pleural derecho, con algunas imágenes densas en la porción declive sugerente de pleurodesis. Ha aparecido moderado a severo derrame pleural izquierdo, determinando atelectasia pasiva del lóbulo inferior ipsilateral. Corazón de tamaño normal. Ha disminuido el derrame pericárdico, el cual presenta un realce parietal, sugerente de tabicación. Grandes vasos mediastínicos de trayecto y calibre conservado. No se observan imágenes de trombos en la circulación pulmonar. Reservorio de quimioterapia sobreproyectado en la región pectoral derecha, cuyo extremo distal se ubica en vena cava superior. Persiste la región osteolítica mal definida en el arco costal posterior izquierdo de C11, sin cambios respecto a estudio previo. No han aparecido nuevas lesiones óseas destructivas en el esqueleto torácico.
Impresión: Extensos focos de condensación bilaterales, sugerente de neumonia multifocal. Derrame pleural bilateral, leve a derecha y de moderada cuantía a izquierda. Derrame pericárdico. Nódulos pulmonares bilaterales y signos de linfangitis carcinomatosa asociado a adenopatías mediastínicas sin cambios. Implante óseo costal izquierdo, sin cambios. Enfisema de pared torácica.